Tomografía computada de tórax
Hallazgos: Examen con artefactos de movimiento y espirado. Artefactos de movimiento especialmente en la regiones inferiores que limitan la evaluación. Se observa un defecto de llene en la rama segmentaria anterior del lóbulo superior derecho, compatible con un trombo. Grandes vasos mediastínicos de trayecto y calibre normal. Arteria pulmonar a nivel de la bifurcación mide 26 mm. Corazón aumentado de tamaño a expensas de ambas aurículas, sin desviación de septo y con relación VD/VI menor a 1. Árbol tráqueo-bronquial principal permeable. Han aumentado los focos de relleno alveolar y las áreas en vidrio esmerilado en ambos campos pulmonares especialmente en los lóbulos inferiores, Derrame pleural bilateral de leve, de mayor cuantía que en el estudio previo. El engrosamiento lineal de los septos inter e intralobulillar bilateral y el retículo periférico no presenta cambios significativos. Adenopatías mediastínicas y retrocrurales sin cambios. Esqueleto torácico sin lesiones infiltrativas. Cambios degenerativos cervicales bajos y dorsales multisegmentarios. Catéter venoso yugular derecho con extremo distal en vena cava superior. Sonda enteral con extremo distal en estómago.
Impresión: Tromboembolismo pulmonar de arteria segmentaria anterior del LSD. Aumento de los focos de relleno alveolar y del derrame pleural bilateral. Signos sugerentes de enfermedad pulmonar intersticial. Adenopatías mediastínicas de aspecto reactivo. Cardiomegalia.